TOMOGRAFÍA COMPUTADA DE TÓRAX
HALLAZGOS: Examen con buena opacificación de la arteria pulmonar y ramas principales, presenta leve artefacto de movimiento hacia la bases. Persiste la gran masa hiliar izquierda de bordes lobulados y realce heterogéneo periférico, con áreas centrales hipodensas de aspecto necrótico y que compromete casi la totalidad del lóbulo superior izquierdo amputando las estructuras broncovasculares y extendiéndose al lóbulo inferior izquierdo hasta el inicio de la bifurcación segmentaria y al mediastino visceral. Comparativamente con examen previo, esta lesión neoplásica se observa de menor tamaño, con diámetro máximo axial de 68 mm (antes 90 mm). Arteria pulmonar y sus ramas principales, a excepción de aquellas amputadas por la masa neoplásica, no muestran imágenes endoluminales sugerentes de trombos. Existe infiltración del pericardio y tejido adiposo extrapleural adyacente, insinuándose en aurícula izquierda a través de las venas pulmonares Tronco de la arteria pulmonar de 29 mm. Aorta torácica de calibre normal, permeable. Arterias bronquiales permeables no dilatadas. Adenopatías mediastínicas en su mayoría sin cambios. Algunas adenopatías han disminuido de tamaño, a modo de ejemplo en cadena mamaria interna izquierda de 11 mm (previo 14) y una paraaórtica de 11 mm (previo 13 mm). En parénquima pulmonar ha agregado nuevas lesiones nodulares, las de mayor tamaño un nódulo cavitado apical derecho de 23 mm de paredes engrosadas y otro nódulo sólido en el segmento basal posterior del lóbulo inferior izquierdo de 20 mm. Las opacidades nodulares descritas estudio previo localizadas en el lóbulo superior derecho y en el segmento apicoposterior del LSI han disminuido levemente de tamaño y densidad, lo que puede reflejar su posible naturaleza inflamatoria infecciosa. Leve aumento difuso de la atenuación del parénquima pulmonar en vidrio esmerilado, algo mayor en el lóbulo inferior derecho y en menor medida en los lóbulos superiores. Moderado enfisema pulmonar centrolobulillar confluente. Atelectasias subsegmentarias bilaterales Tráquea y bronquios derechos permeables. Bronquio traqueal para el lóbulo superior derecho, como variante anatómica. Corazón de tamaño normal. Mínimo cantidad de líquido pericárdico, sin aumento significativo. Cambios degenerativos en columna vertebral. No se observa lesiones óseas infiltrativas evidentes en esqueleto torácico.
IMPRESIÓN: Examen negativo para tromboembolismo pulmonar. Masa pulmonar izquierda de aspecto neoplásico y algunas adenopatías de menor tamaño respecto al estudio previo. Se han agregado un nódulo cavitado apical derecho y otro en lóbulo inferior izquierdo de aspecto metastásico. Dos pequeños nódulos pulmonares apicales derecho e izquierdo de menor tamaño y densidad, que pudieran ser de origen inflamatorio infeccioso. Tenue aumento de atenuación difusa del parénquima pulmonar, pudiera estar en el contexto de un proceso inflamatorio infeccioso sobreagregado o determinado por disímil insuflación pulmonar. Enfisema pulmonar. Resto del examen sin cambios significativos.